TC de tórax

Hallazgos:
Árbol traqueo bronquial principal permeable. Se observa distorsión de la arquitectura pulmonar caracterizada por áreas de fibrosis peribroncovascular con bronquiectasias por tracción y quistes agrupados en ambos lóbulos superiores, además de quistes subpleurales tanto en lóbulos superiores como inferiores. En el lóbulo inferior derecho se observa un patrón extenso de nódulos centrolobulillares mal delimitados. No se observa derrame pleural ni neumotórax. Superficies pleurales y pericardio sin alteraciones. Corazón de tamaño conservado. Grandes vasos mediastínicos de trayecto y calibre conservados, con ateromatosis cálcica aórtica. No se observa linfonodos mediastínicos aumentados de tamaño. Esqueleto torácico sin lesiones traumáticas ni infiltrativas evidentes.

Impresión:
Patrón de fibrosis de predominio peribroncovascular y en lóbulos superiores, posiblemente secuelar de proceso granulomatoso ¿TBC?. Nódulos centrolobulillares en lóbulo inferior derecho, que sugieren un proceso infeccioso activo. Ateromatosis aórtica.